TC DE TÓRAX

HALLAZGOS:
Vía aérea principal permeable. Persiste engrosamiento nodular de 3 mm en la pared lateral izquierda de la traquea, sin variaciones. Han desaparecido los focos de condensación previamente descritos en el lóbulo medio y segmento basal anterior del lóbulo inferior derecho. Ha aparecido un área de compromiso alveolar en vidrio esmerilado en segmento basal posterior del lóbulo inferior derecho. Bandas parenquimatosas densas con calcificaciones y fenómenos de retracción en el ápice del pulmón izquierdo de aspecto residual sin variaciones. Nódulo calcificado de 3 mm en el segmento posterior del lóbulo superior derecho, benigno. Ya no se observan los nódulos en vidrio esmerilado derechos, previamente descritos. No se observa derrame pleural. Grandes vasos mediastínicos de calibre normal. Corazón de tamaño normal. Linfonodos mediastínicos de tamaño normal. Imagen nodular de 6 mm en el lóbulo tiroideo izquierdo.

IMPRESIÓN:
Desaparición de focos de condensación previamente descrito en lóbulo medio y segmento basal anterior del lóbulo inferior derecho y aparición de un área de vidrio esmerilado en el segmento basal posterior del lóbulo inferior derecho. Este patrón migratorio hace plantear el diagnostico de neumonia organizada.